TC de tórax

Descripción de hallazgos:
Vía aérea principal permeable. No se observan focos de condensación. No se observa derrame pleural. Grandes vasos mediastínicos de calibre conservado. Corazón de tamaño normal. Linfonodos mediastínicos de tamaño normal.

Impresión:
Examen sin evidencia de diseminación macroscópica intratorácica.